Tomografía computada de tórax

Hallazgos:
Tubo de traqueostomía a 33 mm de la carina. Bronquios principales permeables. La zona de solución de continuidad de la pared posterior de la tráquea observada en examen previo ya no es visible, ni tampoco se aprecia neumomediastino significativo. Neumotórax derecho moderado - severo con atelectasia pulmonar ipsilateral respetando parcialmente el segmento basal posterior, con desplazamiento del mediastino hacia contralateral. Tubo de drenaje pleural posicionado en hemitórax superior derecho. Han disminuido los focos de condensación y las opacidades parchadas difusas en vidrio esmerilado respecto a estudio anterior Superficies pleurales y pericardio sin alteraciones. No se observa derrame pleural. En mediastino no se observan linfonodos aumentados de tamaño, colecciones ni cambios significativos de atenuación del tejido adiposo. Grandes vasos mediastínicos de calibre normal. Leve menor enfisema de partes blandas de la pared torácica con respecto a estudio previo. Sonda enteral cursando por esófago avanzada hacia el abdomen. Cateter venoso subclavio derecho con extremo distal en vena cava superior. Resto del examen sin cambios significativos.

Impresión:
Neumotórax derecho severo con atelectasia pulmonar derecha asociada. Resolución del neumomediastino y leve menor enfisema de las partes blandas de la pared torácica. El defecto de la pared de la tráquea distal ya no es evidente. Disminución de las opacidades en vidrio esmerilado y de las condensaciones respecto a examen anterior.